Informe de TC de tórax

Hallazgos:
En el lóbulo inferior derecho persisten dos nódulos de 3 mm., sub-pleurales que no han variado respecto a controles previos. No se observa aparición de nuevos nódulos pulmonares. Arbol tráqueo bronquial principal permeable. No hay signos de enfermedad pulmonar intersticial. Corazón y grandes vasos de calibre y trayecto normal, no hay adenopatías mediastínicas.

Impresión:
Control de pequeños nódulos pulmonares, que han permanecido estables respecto a control previo (8 de marzo de 2011).